Tomografía computada de tórax
Descripción de hallazgos: Árbol traqueo-bronquial principal permeable. En este estudio no se evidencia el patrón de “crazy paving” descrito en estudio previo, observándose en su lugar opacidades en vidrio esmerilado, de aspecto probablemente residual.. Se ha agregado nueva opacidad en vidrio esmerilado periférica en el LID. No se observan condensaciones. Opacidades reticulares subpleurales de distribución periférica, sin un gradiente apico-basal evidente. Se asocian algunas bronquiolectasias por tracción, similares a estudio anterior. No se evidencia panalización. Pequeños nódulos sólidos de distribución periférica sin cambios respecto a examen previo. No se observan nódulos sospechosos. Superficies pleurales y pericardio sin alteraciones. Corazón de tamaño normal. Grandes vasos mediastínicos de trayecto y calibre normales. Algunas finas calcificaciones aorticas. No se observan linfonodos mediastínicos aumentados de tamaño. Linfonodos subcarinales e hiliares derechos calcificados sin cambios. Esqueleto torácico sin lesiones traumáticas ni infiltrativas evidentes.
Impresión: Opacidades en vidrio esmerilado bilaterales, posiblemente residuales. Foco de vidrio esmerilado en LID de reciente aparición, inespecífico. Enfermedad pulmonar difusa con fibrosis, con patrón de posible UIP.